Tomografía computada de tórax
Descripción de hallazgos: Aorta de torácica de calibre y trayecto normal, sin disección ni hematoma mural. Arteria pulmonar en de calibre normal, sin defectos de llene en sus ramas principales, lobares ni segmentarias, que sugieran tromboembolismo. Venas cava superior, yugulares internas, subclavias y axilares permeables. Corazón de tamaño normal, sin derrame pericárdico. Principales arterias coronarias permeables. Sin adenopatías mediastínicas. Vía aérea central permeable. No identifico focos de condensación. Bandas atelectásicas subsegmentarias en ambos lóbulos inferiores y lóbulo medio. Nódulo sólido de 6 mm, con pequeñas calcificaciones en segmento lateral del lóbulo medio (imagen 183), otro nódulo de similares características también de 6 mm en segmento superior del lóbulo inferior derecho (imagen 153), ambos indeterminados. Otras dos imágenes poligonales en el lóbulo medio con aspecto de linfonodos. No se identifica derrame pleural ni neumotórax.
Impresión: Sin evidencia de síndrome aórtico agudo. Pequeño nódulos sólidos indeterminados, sugiere control con TC de tórax sin contraste en seis meses.